INFORME DE TC DE TÓRAX
HALLAZGOS: Tráquea y bronquios principales permeables. No se observa imágenes de condensación, derrame pleural ni nódulos pulmonares sospechosos. Finas bandas atelectásicas lingulares. Corazón de tamaño aumentado, con dispositivo de marcapaso con caja en pared torácica derecha y electrodos cuyos extremos se encuentran en aurícula y ventrículo derechos. Anillo metálico en la valvular mitral. Calcificaciones en plano valvular aórtico. No se observa derrame pericárdico. Grandes vasos mediastínicos de trayecto y calibre normales. Leve ateromatosis calcificada aortica y de vasos supra-aórticos. No se observan linfonodos mediastínicos aumentados de tamaño. Reservorio de quimioterapia ubicado en el plano subcutáneo de la región pectoral izquierda con extremo de catéter en vena cava superior. Escasa representación del medio de contraste a nivel del tronco venoso braquiocefálico izquierdo, con circulación colateral, muy posiblemente en contexto de trombosis crónica. Suturas metálicas de esternotomía. Pequeñas calcificaciones mamarias bilaterales. Esqueleto torácico sin lesiones.
IMPRESIÓN: Sin signos de diseminación intratorácica. Resto del estudio sin cambios significativos.